TOMOGRAFÍA COMPUTADA DE TÓRAX

DESCRIPCIÓN DE HALLAZGOS:
Vía aérea principal permeable. Extenso vidrio esmerilado bilateral de predominio central y mayores en los lóbulos superiores, asociados a pequeños focos nodulares de relleno alveolar y engrosamiento septal y del intersticio axial, no presentes en examen previo. También ha aparecido moderado derrame pleural bilateral. Grandes vasos del mediastino permeables y de calibre normal. Corazón de tamaño normal. Leve cantidad de líquido pericárdico. Linfonodos mediastínicos paratraqueales derechos, subcarinales e hiliares bilaterales con áreas hipodensas de hasta 12 mm, sin cambios significativos. Esqueleto torácico sin lesiones infiltrativas.

IMPRESIÓN DIAGNÓSTICA:
Compromiso alveolar multifocal de aspecto inflamatorio - infeccioso, altamente sugerente de germen oportunista. Derrame pleural bilateral moderado. Algunos signos de edema pulmonar. Adenopatías mediastínicas e hiliares.